Informe de TC de tórax
Hallazgos: Examen técnicamente adecuado, con buena opacificación de la arteria pulmonar y sus ramas. No se observan defectos de llene en el árbol arterial pulmonar compatibles con trombos. El tronco de la arteria pulmonar mide de 33 mm de diámetro. Aumento de tamaño cardiaco a expensas principalmente de ambas aurículas, con corazón de tamaño global límite normal. Relación VD/VI < 1. Grandes vasos mediastínicos sin alteraciones. Prótesis en válvula aórtica. Ateromatosis calcificada aórtica. Múltiples adenopatías mediastínicas de hasta 11 mm, principalmente paratraqueales bilaterales, prevasculares e hiliares derechas. También se observa adenopatías cervicales de hasta 10 mm. Árbol traqueo-bronquial principal permeable. Pequeño traqueocele superior derecho de 4 mm. Leve derrame pleural basal izquierdo y moderado basal derecho, asociado a atelectasias pasivas bilaterales. A izquierda también se observa un área de derrame loculado de aproximadamente 28 mm en relación a la porción más cefálica de la cisura. Áreas de patrón en mosaico, principalmente en ambas bases pulmonares, asociado a engrosamiento septal. No se observan nódulos de aspecto sospechoso. Marcapasos pectoral izquierdo con electrodo situado en VD. Cuatro suturas de esternotomía indemnes. Cambios degenerativos de la columna dorsolumbar, con osificación del ligamento longitudinal anterior. No se observan lesiones óseas traumáticas ni destructivas. En el segmento hepático II se identifica una lesión hipervascular de 15 mm, con realce periférico.
Impresión: Examen sin evidencia de tromboembolismo pulmonar ni patología aórtica agudos. Edema pulmonar y derrame pleural bilateral, a izquierda con un pequeño lóculo, el contexto de cardiomegalia y dilatación de la arteria pulmonar como signos de hipertensión pulmonar. Múltiples adenopatías mediastínicas, inespecíficas. Lesión hipervascular en el segmento hepático II, que se sugiere caracterizar dirigidamente. Cambios degenerativos de columna dorso lumbar asociada a osificación de ligamento longitudinal anterior.